Tomografía computada de tórax

Hallazgos:
Arbol traqueobronquial principal permeable. Grandes vasos mediastínicos de trayecto y calibre normal. Pulmones bien insuflados sin sombras de condensación. El nódulo del segmento superior del lóbulo inferior derecho ha permanecido estable. Los otros pequeños nódulos pulmonares no han variado de tamaño. No ha aparecido nuevos nódulos pulmonares. No se observa derrame pleural. No se observa linfonodos mediastínicos aumentados de tamaño. Corazón de tamaño normal.

Impresión:
Control de cáncer testicular con nódulos pulmonares estables.